TC de tórax

Hallazgos:
Examen técnicamente adecuado. Dilatación y defectos de llene centrales en arteria lobar inferior derecha y sus ramas, arterias segmentarias medial y lateral del lóbulo medio y todos los segmentos basales del inferior izquierdo. Tronco de la arteria pulmonar de calibre normal, mide 25 mm de diámetro. Cámaras cardiacas de tamaño conservado, con relación VD/VI < 1. Restantes vasos mediastínicos sin alteraciones. No se observa linfonodos mediastínicos aumentados de tamaño. Superficies pleurales y pericardio sin alteraciones. Árbol traqueo-bronquial principal permeable. Algunas atelectasias subsegmentarias bibasales. No se identifica imágenes de condensación ni nódulos mayores de 5 mm. Esqueleto torácico sin lesiones traumáticas ni infiltrativas evidentes.

Impresión:
Hallazgos compatibles con tromboembolismo pulmonar agudo bilateral, sin signos de sobrecarga ventricular derecha.